Informe de TC de tórax
Antecedentes clínicos de estudio de nódulo paracardíaco izquierdo. Hallazgos. Tráquea y bronquios de calibre normal, permeables. Ascenso diafragmático izquierdo. Extenso foco de condensación en lóbulo superior izquierdo con áreas de vidrio esmerilado periférica. Pequeños focos de condensación parcheados y vidrio esmerilado peribroncovasculares en segmentos del lóbulo superior derecho e inferior izquierdo. Nódulos centrolobulillares y escaso patrón en árbol en brote. Nódulo pulmonar sólido de 5 mm en lóbulo medio (imagen 205). Atelectasia subsegmentaria en lóbulo inferior izquierdo. Leve derrame pleural izquierdo. Corazón de tamaño normal. Calcificación en arteria coronaria. Arteria pulmonar de 24 mm. Aorta de calibre normal, con placa ateroma calcificadas en el cayado. Tronco vasculares supraaórticos de calibre normal, con pequeñas placas calcificadas en tronco braquiocefálico. No se identifican adenopatías en mediastino. Linfonodo de 7mm paraórtico izquierdo. Pequeña hernia hiatal por deslizamiento. Lesión de estirpe lipomatosa intramuscular de 11 mm músculo pectoral mayor derecho. Imágenes radiolúcidas cuerpos vertebral dorsal deaspecto no agresivo. No se identifican lesiones óseas destructivas.
Impresión: Focos de condensación multifocal y rellene bronquiolar bilateral que probablemente correspondan a fenómenos inflamatorio - Infecciosos en evolución. Leve derrame pleural izquierdo. Nódulo pulmonar aislado en el lóbulo medio, indeterminado. Leve ateromatosis aorto-coronaria. Placas calcificadas en tronco vasculares supraaórticos. Pequeña hernia hiatal.